Antecedentes clínicos: Obs tromboembolismo pulmonar.
Descripción de hallazgos: En el territorio vascular pulmonar se observan defectos de llene segmentario y subsegmentarios compatibles con trombos en el lóbulo superior e inferior derecho y el lóbulo inferior izquierdo. El tronco de a arteria pulmonar de calibre conservado, mide 25 mm. Corazón con aumento relativo del VD. La relación VD - VI es mayor de 1. El septo interauricular desviado a derecha. No se observan trombos intracavitarios. Aorta torácica trayecto y calibre normal. Placas de ateroma la pared aórtica y arterias coronarias. Linfonodos hiliares y mediastínicos normales. Tráquea y bronquios permeables. Banda atelectásicas subsegmentarias posteriores bilaterales. No se observa derrame pleural. Signos daño hepático crónico como hallazgo incidental.
Impresión: Compatible con tromboembolismo pulmonar segmentario y subsegmentario. Aumento relativo de tamaño del VD. Banda atelectásicas basales posteriores bilaterales.